Informe de TC de tórax

Descripción de hallazgos:
Árbol traqueo bronquial permeable. Estructuras vasculares mediastínicas sin alteraciones, salvo algunas placas calcificadas en las paredes aórticas. No se observa linfonodos mediastínicos aumentados de tamaño. Cámara cardíaca de tamaño normal. No se observa derrame pleural. Pequeñas hernias diafragmáticas posteriores con contenido adiposo. Finas imágenes lineales de aspecto residual en el segmento apical del lóbulo superior derecho. Nódulo de 4 mm de diámetro en el segmento apical del lóbulo superior derecho. Nódulo de 3 mm de diámetro en el segmento ápico posterior del lóbulo superior izquierdo. Tres nodulos de 4 mm en el segmento superior del lobulo inferior derecho, uno de ellos paracisural y el otro asosado a la superificie pleural. Nódulo tenue de 3 mm de diámetro en el núcleo del lóbulo inferior derecho en la zona de bifurcación de los segmentos basales. Nódulo de 3 mm de diámetro en el segmento basal lateral del lóbulo inferior izquierdo.

Impresión diagnóstica:
Pequeños nódulos pulmonares de naturaleza indeterminada. Ateromatosis cálcica aórtica. Lesiones de aspecto residual en el lóbulo superior derecho.